Tomografía computada de tórax
Descripción de hallazgos: Árbol traqueo-bronquial principal permeable. Pulmones adecuadamente insuflados, sin imágenes de condensación ni nódulos sospechosos. Superficies pleurales y pericardio sin alteraciones.2683673,1 Corazón de tamaño aumentado a expensas de la aurícula izquierda. Imágenes cálcicas de los velos valvulares aórticos. Grandes vasos mediastínicos de trayecto y calibre normales. Pequeñas placas ateromatosas del arco aórtico y de la raíz aórtica. No se observa linfonodos mediastínicos aumentados de tamaño. Esqueleto torácico sin lesiones. Hernia hiatal por deslizamiento, con ascenso del fondo gástrico al tórax.2683673,1 Clips quirúrgicos en lecho vesicular.
Impresión: Cardiomegalia a expensas de la aurícula izquierda. Ateromatosis aórtica. Hernia hiatal por deslizamiento.